TC de tórax
Hallazgos: Examen técnicamente adecuado, con buena opacificación de la arteria pulmonar y sus ramas.Se observa trombos multisegmentarios que comprometen las arterias de la língula, de los segmentos anterior y ápicoposterior de LSI, y segmento basal-lateral del LII. Tronco de la arteria pulmonar de 25 mm de diámetro. Cámaras cardiacas de tamaño conservado, con relación VD/VI < 1. Grandes vasos mediastínicos sin alteraciones. Calcificaciones parietales de la aorta y arterias coronarias. No se observan linfonodos mediastínicos aumentados de tamaño. Derrame pleural laminar izquierdo. Árbol traqueo-bronquial principal permeable. Pulmones adecuadamente insuflados, opacidades en vidrio esmerilado y condensaciones-atelectásicas a nivel basal lateral posterior de LII y segmento superior de LID. En los cortes de hemiabdomen superior se observa aumento de tamaño del páncreas, asociado a aumento de la densidad del tejido adiposo adyacente y engrosamiento de las fascias, con líquido peripancreático especialmente a nivel de la cola.Dilatación de la vía biliar extrahepática.
Impresión: Tromboembolismo pulmonar, sin sobrecarga ventricular. Opacidades difusas en vidrio esmerilado y condensaciones-atelectásicas a nivel basal lateral posterior de LII y segmento superior de LID. Derrame pleural laminar izquierdo. Ateromatosis aórtica y de arterias coronarias. Signos de pancreatitis aguda.Dilatación de la vía biliar.